Descripción de hallazgos:
Árbol tráqueo bronquial principal permeable. Grandes vasos mediastínicos de trayecto y calibre normal. Pulmones adecuadamente insuflados, sin imágenes de condensación ni nódulos. No se observa derrame pleural ni neumotórax. No se observan linfonodos mediastínicos aumentados de tamaño. Corazón de tamaño normal. No se observa derrame pericárdico. Leve espondilosis dorsal.

Impresión:
Examen sin signos de diseminación de enfermedad de base.